TC DE TÓRAX
HALLAZGOS: Válvula aórtica tricúspide de velos finos no calcificados con movilidad normal. Medidas de la aorta (en mm): Segmento Medida anillo 25 Porción sinusal 43.6 Unión sino-tubular 32 x 30 Aorta ascendente proximal 35 x 33 Aorta ascendente distal 26 x 26 Arco aórtico transverso 23 x 20 Istmo 21 x 23 Aorta descendente 20x 14 Origen de la arteria coronarias son los habituales. Tronco de la arteria pulmonar de 26 mm de diámetro. Corazón de tamaño normal. No se visualiza derrame pericárdico. No se identifican adenopatías mediastínicas ni hiliares. Tráquea y bronquios principales permeables. No se visualiza imágenes de condensación ni nódulos. Superficies pleurales sin alteraciones. No hay derrame pleural. Incidentalmente se observa pectus carinatum e inclinación del esternón con el lado izquierdo más alto.
IMPRESIÓN: Dilatación de la raíz aórtica con diámetro máximo 43,6 mm. Pectus carinatum.